TC de tórax
Hallazgos: Árbol tráqueo-bronquial principal permeable. No observo imágenes de condensación. Neumotórax de moderada cuantía izquierdo asociado a atelectasias parciales de língula y lóbulo inferior y leve desplazamiento del mediastino hacia la derecha. Opacidades reticulares periféricas pulmonares derechas, mayores en el lóbulo inferior, asociadas a escasas bronquiolectasias por tracción. No se observa panal. Opacidad nodular de 12 mm en el segmento basal lateral del lóbulo inferior derecho subpleural (imagen 120). Pequeño nódulo de 3 mm en el lóbulo superior izquierdo, calcificado, benigno. Nódulo de 3 mm en el segmento anterior de lóbulo superior derecho (imagen 88), No se observa derrame pleural. Corazón de tamaño normal con pericardio fino. Calcificaciones coronarias. Grandes vasos mediastínicos de trayecto y calibre conservado. Dispositivo de marcapaso subcutáneo pectoral izquierdo con sus electrodos con su extremo distal en aurícula derecha y ventrículo derecho. Mínimo enfisema de partes blandas asociado. Ateromatosis de la aorta y de troncos supraaórticos. No se observan linfonodos mediastínicos aumentados de tamaño. Esqueleto torácico sin lesiones óseas traumáticas ni destructivas.
Impresión diagnóstica: Neumotórax izquierdo moderado. Signos de enfermedad pulmonar difusa con algunos elementos de fibrosis. Opacidad nodular del lóbulo inferior derecho de naturaleza indeterminada. Se sugiere controlar. Ateromatosis aortocoronaria y de troncos supraaórticos.